Tomografía computada de tórax
Hallazgos: Árbol traqueo-bronquial principal permeables. Pulmones adecuadamente insuflados, sin imágenes de condensación. Finas opacidades reticulares periféricas en segmentos posteriores del lóbulo inferior derecho, sin cambios. Pequeños nódulos pulmonares de hasta 2 mm sin cambios. Superficies pleurales y pericardio sin alteraciones. Corazón de tamaño normal. Grandes vasos mediastínicos de trayecto y calibre conservado. El tronco de la arteria pulmonar mide 24 mm. Linfonodos mediastínicos de tamaño conservado. Cambios degenerativos de columna dorsal. No se observan lesiones óseas destructivas en el esqueleto torácico.
Impresión: Examen sin cambios significativos.